TOMOGRAFÍA COMPUTADA DE TÓRAX

HALLAZGOS:
Vía aérea principal permeable con engrosamiento bronquial difuso. Opacidades en vidrio esmerilado bibasales, subpleurales, de predominio los segmentos pulmonares posteriores. No se identifican nódulos pulmonares mayores de 5 mm. No se observa derrame pleural. Corazón de tamaño normal, con escaso derrame pericárdico. Grandes vasos mediastínicos de calibre normal. Ateromatosis calcificada aórtica, de vasos supraaórticos y arterias coronarias. Múltiples linfonodos mediastínicos prominentes. Leves cambios degenerativos intervertebrales multisegmentarios.

IMPRESIÓN:
Opacidades en vidrio esmerilado bibasales asociadas a engrosamiento bronquial difuso, posiblemente en contexto inflamatorio-infeccioso. Escaso derrame pericárdico. Ateromatosis calcificada aórtica, de vasos supraaórticos y arterias coronarias.